Informe de TC de tórax

Hallazgos:
Vía aérea principal permeable. Cánula de traqueostomía bien posicionada. Leve derrame pleural bilateral, similar a derecha y que ha aumentado discretamente a izquierda. Cambios cicatriciales pleuropulmonares anteriores en el lóbulo superior derecho, sin cambios. Persisten sin variación significativa los pequeños focos de condensación y las opacidades nodulares bilaterales. Los dos pequeños focos de condensación en el segmento apicoposterior del lóbulo superior izquierdo y en la língula, tampoco muestran variación significativa. Bandas atelectásicas subsegmentarias bilaterales, algo mayores en bases pulmonares. Leve enfisema centrolobulillar. Grandes vasos mediastínicos permeables. Calcificaciones parietales aórticas y de los troncos supraaórticos. Corazón de tamaño normal. Calcificaciones coronarias. No se observa derrame pericárdico. Adenopatías paratraqueales e hiliares bilaterales de hasta 12 mm, algo mayores en hilio derecho. Linfonodos prevasculares de hasta 8 mm, sin variación significativa. Pequeña hernia hiatal por deslizamiento en el cursando por esófago avanzada al abdomen. No han aparecido lesiones óseas destructivas evidentes en el esqueleto torácico. Se han retirado los catéteres venosos yugular izquierdo y epicutáneo derecho. El catéter venoso yugular derecho con extremo distal en vena cava superior. Resto del estudio sin cambios significativos.

Impresión diagnóstica:
Persisten sin variación significativa los pequeños focos de condensación y opacidades nodulares bilaterales. Leve derrame pleural bilateral.